TC de tórax
Hallazgos: Al comparar con estudio anterior ha disminuido significativamente el patrón micronodular. En este control se observa condensación en el pulmón derecho de distribución central, peribronquial comprometiendo los tres segmentos, aunque principalmente el lóbulo superior. En el pulmón izquierdo se visualizan también focos de condensación de distribución peribronquial y central, en menor magnitud que en el pulmón izquierdo con focos principalmente en el lóbulo superior. Adyacente a estas condensaciones se observan algunas opacidades nodulares, algunas de distribución peribronquial y otras centrolobulillares. Las regiones basales se observan libres. No hay derrame pleural. En el mediastino destaca la presencia de múltiples adenopatías con centro hipodenso, de aspecto necrótico y periferia captante, como se observan en casos de tuberculosis y visibles también en estudio anterior. Leve derrame pericárdico. Corazón de tamaño normal. Hígado aumentado de tamaño.